TC de tórax
Hallazgos: Vía aérea principal permeable, con secreciones en el lumen de la tráquea. Engrosamiento difuso de las paredes bronquiales y algunos fenómeno de impactación mucosa en la vía aérea distal. No se identifica focos de condensación. Patrón de atenuación en mosaico pulmonar bilateral, con tenues opacidades en vidrio esmerilado, parcheadas, bilaterales, de predominio central y lóbulos inferiores. Estas opacidades se asocian a escasas densidades centrolobulillares periféricas, principalmente en los lóbulos superiores. En adquisiciones en espiración, no se debe demuestra significativo atrapamiento aéreo. Nódulo calcificado de 3 mm en el segmento basal posterior del lóbulo inferior derecho, benigno (imagen 115). Banda parenquimatosa en el segmento medial del lóbulo medio de aspecto residual. Nódulos sólidos paracisurales bilaterales de morfología poligonal de hasta 6 mm, compatibles con linfonodos intrapulmonares. No se observa nódulos pulmonares sospechosos. No se observa derrame pleural ni engrosamientos parietales. Corazón de tamaño normal. Linfonodos mediastínicos de hasta 10 mm en la región paratraqueal inferior izquierda. Presencia de tejido tímico en mediastino anterior. Grandes vasos del mediastino sin alteraciones. No se identifica lesiones óseas destructivas. Calcificaciones de 2 mm en ambos senos renales.
Impresión: Signos inflamatorios bronquiales y opacidades en vidrio esmerilado bilaterales, probablemente de origen inflamatorio-infeccioso. Nefrolitiasis bilateral no obstructiva.